DESCRIPCIÓN DE HALLAZGOS:
Artefacto de movimiento respiratorio. Árbol traqueo-bronquial principal permeable. Leve retículo subpleural asociado a escasas bronquiolectasias retracción, sin panalización. Bronquiectasias quísticas en segmento superior del lóbulo inferior izquierdo. Trazas de enfisema apical bilateral de distribución centrolobulillar. No se identifican focos de condensación ni nódulos sospechosos. Pequeña placa pleural calcificada en lóbulo superior izquierdo. Resto de superficies pleurales y pericardio sin alteraciones. Corazón de tamaño aumentado. Calcificaciones coronarias y en las válvulas aortica y mitral. Grandes vasos mediastínicos de trayecto y calibre normales. Ateromatosis aortica y de los vasos supra-aórticos. No se observa linfonodos mediastínicos aumentados de tamaño. Esqueleto torácico sin lesiones traumáticas ni infiltrativas evidentes. Bocio con nódulos tiroideos hipodensos bilaterales de hasta 6 mm. Pequeña hernia hiatal por deslizamiento.

IMPRESIÓN:
Enfermedad pulmonar intersticial fibrosante leve. Bronquiectasias en el lóbulo inferior izquierdo. Enfisema pulmonar. Cardiomegalia. Ateromatosis aórtica, coronaria y supra-aórtica. Bocio nodular. Hernia hiatal.